Informe de TC de tórax

Descripción de hallazgos:
Se obtiene una adecuada opacificación de la arteria pulmonar y sus ramas, las que se observan permeables y sin imágenes endoluminales sugerentes de trombos. Tronco de la arteria pulmonar de calibre normal (2.7 cm). Tronco braquiocefálico derecho, presenta ocupación de su lumen con imagen compatible con trombo. Vena cava superior permeable, con flujo de múltiples colaterales. Vena braquiocefálica izquierda con flujo filiforme. Se observa gran desarrollo de vasos colaterales, que se comunican con las arterias mamarias internas y vasos superficiales. Árbol tráqueo bronquial principal permeable. Foco de condensación con broncograma aéreo de segmentos basales del lóbulo inferior izquierdo, asociado a mínimo derrame pleural. Corazón aumentado de tamaño principalmente con hipertrofia de la pared del ventrículo izquierdo. No se observa derrame pericárdico. No observo linfonodos mediastínicos mayores a 10 mm. Sonda naso enteral ubicada en esófago con extremo distal dirigido hacia estómago.

Impresión:
Examen negativo para trombo-embolismo pulmonar. Trombosis del tronco braquiocefálico derecho. Foco de condensación pulmonar basal izquierdo. Gran desarrollo de vasos colaterales. Cardiomegalia, e hipertrofia ventricular izquierda.